Informe de TC de tórax

Antecedentes clínicos:
Aneurisma torácico, se cuenta con exámenes previos, último de septiembre de 2017.

Hallazgos:
Aorta torácica permeable. No se observa flap de disección, hematoma intramural ni cambios inflamatorios perivasculares. Cambios quirúrgicos de reemplazo de aorta ascendente, sin signos de complicación, con calibre normal. Orígenes de arterias coronarias, troncos supraaórticos, tronco celíaco, arteria mesentérica superior y arterias renales permeables y de calibre normal. El diámetro máximo de la aorta torácica está en el segmento descendente proximal, mide 46 x 45 mm y ha permanecido estable. Placas de ateroma parcialmente calcificadas parietales aórticas. La aorta descendente dilatada presenta un trombo parietal crónico, cuyo espesor máximo es de 22 mm y que en examen previo era de 18 mm. Tronco arterial pulmonar de calibre normal, con leve dilatación de sus ramas principales, especialmente la rama izquierda. No se observa trombos. Corazón con dilatación de la aurícula izquierda. No se observa derrame pericárdico. No se observa adenopatías ni derrame pleural. Vía aérea principal permeable. No se observa focos de condensación ni nódulos pulmonares sospechosos. Atelectasia crónica basal posterior en el lóbulo inferior izquierdo. Esqueleto torácico sin lesiones infiltrativas. Alambres de esternotomía continuos.

Impresión diagnóstica:
Aneurisma de aorta descendente proximal, estable en tamaño, parcialmente trombosado, con leve aumento de espesor del trombo parietal. Resto del estudio sin variaciones significativas.